TC de tórax

Hallazgos:
Examen técnicamente limitado por pulmones hipoinsuflados y artefactos por movimiento respiratorio. En estas condiciones: Árbol traqueobronquial principal permeable. Opacidades en vidrio esmerilado que compromenten todos los lóbulos pulmonares, de predominio periférico y hacia la base derecha. Bandas atelectásicas subsegmentarias. Superficies pleurales y pericardio sin alteraciones. No se observa derrame pleural. Corazón de tamaño normal. Grandes vasos mediastínicos de trayecto de calibre normal. Ateromatosis aórtica. No se identifican linfonodos mediastínicos mayores de 10 mm. No se observan lesiones óseas de aspecto agresivo.

Impresión:
Opacidades en vidrio esmerilado de ambos campos pulmonares. Considerar neumonía multifocal con patrón indeterminado para COVID-19 en el diagnóstico diferencial. Ateromatosis aórtica.